Informe de TC de tórax

Descripción de hallazgos:
Se logra adecuado contraste a nivel de arteria pulmonar y sus ramas segmentarias. Defectos de llene endoluminales compatibles con trombos en ramas para el segmento lingular superior e inferior, segmento posterior basal del lóbulo inferior derecho, segmento lateral del lóbulo medio y subsegmentarias a nivel del segmento anterior del lóbulo superior derecho y anterior basal del lóbulo inferior derecho. Arteria pulmonar de calibre normal, mide hasta 24mm de diámetro máximo. La relación ventrículo derecho - ventrículo izquierdo es menor a 1 y no se observa desviación del tabique interventricular hacia la izquierda. Aorta toráxica y troncos arteriales supra aórticos de calibre normales y permeables. Corazón de tamaño normal, sin derrame pericardico. Árbol tráqueo-bronquial principal de calibre normal y permeable. Pulmones bien insuflados, sin condensación ni nódulos. No hay derrame pleural ni neumotórax. No se observa linfonodos mediastínicos mayores a 10 mm.

Impresión:
Tromboembolismo pulmonar de ramas segmentarias, sin signos de sobrecarga ventricular derecha.